Informe de TC de tórax
Hallazgos: Adecuado contraste de la arteria pulmonar y sus ramas, no se observaron trombos. Corazón de tamaño normal, leve derrame pericárdico. Aorta permeable y de calibre normal. No se observa derrame pleural o adenopatías. Ascenso diafragmático derecho. Vía aérea principal permeable. No se observaron focos de condensación ni nódulos pulmonares de carácter sospechoso. Bandas atelectásicas en el segmento basal anterior del lóbulo inferior derecho. Pequeña lesión hipodensa en el cuerpo vertebral T10, inespecífica
Impresión: Sin evidencias de tromboembolismo pulmonar. Leve derrame pericárdico.